Descripción de hallazgos:
Árbol traqueobronquial principal permeables. Secuelas de traqueostomía. Extensos foco de condensación periféricos parchados de los lóbulos inferiores y segmento lingular inferior, presentan la mayoría signo del halo reverso y distribución perihiliar lobulillar. Otros pequeños focos nodulares en opacidad de vidrio esmerilado, predominantemente periféricos bilaterales. Opacidad pulmonar focal periférica en el segmento lateral del lóbulo medio, sólida, determina retracción bronquial y de la cisura menor, pudiera ser secuelar. Nódulo cavitado de 4 mm en segmento basal posterior izquierdo (Imagen 221). Nódulo sólido de 5 mm en el segmento apical del lóbulo superior derecho (66). Dos nódulos cisurales izquierdos y otro en la cisura mayor derecha de hasta 8 mm, que puede corresponder a linfonodos. Quistes pulmonares bilaterales de pared fina, el de mayor tamaño en el lóbulo superior derecho de 33 mm. No se observa derrame pleural ni pericárdico. Corazón de tamaño normal. Grandes vasos mediastínicos de trayecto y calibre conservados. Reservorio quimioterapia en región pectoral derecha con extremo distal de catéter en unión cavo-atrial. Leve neumomediastino de distribución superior y a la derecha. Adenopatías paratraqueal derecha y subcarinal de hasta 12 mm. En esqueleto torácico no se observan lesiones óseas destructivas. Cambios degenerativos dorsales. Área de esclerosis en el cuerpo vertebral de T9, inespecífico. Irregularidad cortical de la cara anterior del cuerpo vertebral L2, Pequeños nódulos tiroideos bilaterales hipodensos.

Impresión:
Focos de condensación y en vidrio esmerilado bilaterales, que, por sus características, sugieren neumonía organizada. Adenopatías mediastínicas. Quistes pulmonares bilaterales. Nódulo pulmonar apical derecho y pequeño nódulo cavitado basal izquierdo, de naturaleza indeterminada. Leve neumomediastino. Pequeños nódulos tiroideos. Foco esclerótico vertebral dorsal y lesión osteolítica vertebral lumbar superior, de naturaleza indeterminada.